Antecedentes:
Obs neumopatía intersticial

Descripción de hallazgos:
Árbol tráqueo-bronquial principal permeable. Tenues opacidades en vidrio esmerilado conpatrón en mosaico bilateral, que se acentúa en los cortes en espiración y en algunas zonas cumple criterios de atrapamiento aéreo. Nódulo sólido de 5 mm en segmento basal posterior del lóbulo inferior izquierdo (imagen 156). Superficies pleurales y pericardio sin alteraciones. Corazón levemente aumentado de tamaño. Prótesis valvular mitral y aórtica. El tronco de arteria pulmonar de calibre conservado. No observo linfonodos mediastínicos mayores a 10 mm. Aumento de calibre de la aorta ascendente, mide hasta 40 mm. Placas de calcio en la pared aórtica. Linfonodos hiliares y mediastínicos de tamaño normal. Alambres metálicos de esternotomía continuos. Esqueleto torácico sin lesiones traumáticas ni destructivas.

Impresión:
Patrón en mosaico bilateral de aspecto infiltrativo con algunas áreas de atrapamiento aéreo. Este patrón podría estar relacionado con un contexto post infeccioso, neumonía intersticial no específica o neumonitis por hipersensibilidad.